TC de tórax

Hallazgos:
Árbol tráqueo-bronquial principal permeable. Se confirma compromiso pulmonar difuso, caracterizado por opacidades parcheadas en vidrio esmerilado, corticales, que predominan en los lóbulos inferiores. No se observa áreas de panalización ni bronquioloectasias por tracción. Bandas atelectásicas en ambos lóbulos superiores. No observo derrame pleural ni pericárdico. En mediastino no hay adenopatías, la arteria pulmonar se ve aumentada de calibre hasta 30 mm, la aorta es de calibre normal. Corazón de tamaño normal. Los cortes que incluyen abdomen muestran esplenomegalia.

Impresión diagnóstica:
Compatible con enfermedad pulmonar difusa, el patrón tomográfico corresponde a NSIP. Signos de hipertensión pulmonar.